TC de tórax

Hallazgos:
Estudio sin contraste, lo que limita la caracterización de los hallazgos descritos. En el lóbulo superior derecho se observa masa pulmonar sólida de 88 x 84 x 72 mm, la cual contacta pleura adyacente y alcanza hasta la región hiliar y mediastínica paratraqueal derecha. Contacta el bronquio fuente derecho hasta las cercanías de la carina y contacta la vena cava superior. La rama derecha de la arteria pulmonar no se define en este estudio sin contraste. La masa produce obliteración casi completa del bronquio lobar superior con respecto parcial del bronquio del segmento anterior. En el segmento lingular inferior se observa un nódulo sólido de 25 mm de diametro mayor, de forma lobulada (imagen 178). Nódulo sólido de 3 mm (imagen 216) basal lateral derecho. En la región basal y apical derecha se observa engrosamiento liso de septos interlobulillares. Resto de árbol tráqueo bronquial principal permeable. Leve derrame pleural derecho sin evidentes engrosamientos pleurales. Adenopatía subcarinal de 17 mm. Adenopatías periesofágicas. Las adenopatías hiliares y paratraqueal derecha se confunden con la masa descrita que alcanza hasta la región hiliar. Adenopatías cervicales múltiples de hasta 18 mm. Corazón de tamaño normal. Carótida común izquierda se origina de tronco bráquiocefálico, variante anatómica. Resto de grandes vasos de calibre y trayecto conservados. Ateromatosis aorto-coronaria. Esqueleto torácico sin lesiones infiltrativas evidentes. Aplastamiento del cuerpo vertebral de T8. Cambios degenerativos multisegmentarios. Clips quirúrgicos en unión gastroesofágica. Quistes renales derechos. Glándulas suprarrenales normales.

Impresión:
Masa pulmonar superior derecha de aspecto neoplásico, que contacta la superficie pleural y alcanza hasta la región hiliar derecha Nódulo pulmonar contralateral que puede corresponder a diseminación del tumor primario o una lesión sincrónica. Adenopatías mediastínicas y cervicales. Engrosamiento septal derecho que puede estar dado por invasión o bloqueo linfático. Leve derrame pleural derecho. Ateromatosis aortocoronaria.